Informe de TC de tórax

Descripción de hallazgos:
Paciente con tubo de traqueostomía bien posicionada, cuyo extremo distal se encuentra a 50 mm de la carina. Árbol traqueo-bronquial principal permeable con escasas secreciones en la tráquea. Leve engrosamiento de paredes bronquiales hacia segmentos basales posteriores de ambos lóbulos inferiores. Persisten atelectasias basales posteriores las cuales han aumentado a izquierda. Escasas opacidades en vidrio esmerilado y algunos de relleno alveolar. Pequeño derrame pleural laminar basal izquierdo. Pericardio sin alteraciones. Corazón de tamaño normal. Leve cantidad líquido pericárdico. Tronco de la arteria pulmonar mide 30 mm, el resto de los grandes vasos mediastínicos son de calibre y trayecto conservado. No se observan linfonodos mediastínicos aumentados de tamaño. Esófago enhebrado por sonda enteral con extremo distal en estómago. Esqueleto torácico sin lesiones.

Impresión:
Atelectasias bibasales bilaterales. Derrame pleural marginal izquierdo.